Tomografía computada de tórax

Hallazgos:
Examen técnicamente adecuado, con buena opacificación de la arteria pulmonar y sus ramas. La masa pulmonar sólida del lóbulo superior derecho se extiende hasta la región hiliar y mediastínica derecha, englobando las principales ramas derechas de la arteria pulmonar y amputando alguna de las ramas para el lóbulo superior derecho, contactando ampliamente la vena cava superior, la que se encuentra permeable con algunas imágenes sugerentes de trombos. La masa también comprime el bronquio fuente derecho y oblitera el bronquio lobar superior. No se observan defectos de llene en las restantes ramas de la árbol arterial pulmonar que sugieran trombos. Tronco de la arteria pulmonar aumentado de calibre, mide hasta 32 mm de diámetro. Cámaras cardiacas de tamaño conservado, con relación VD/VI < 1. Resto de árbol tráqueo bronquial principal permeable. Nódulo sólido lingular inferior de 25 mm, sin cambios significativos. Otro nódulo de 3 mm en el segmento basal lateral del lóbulo inferior derecho, sin cambios. Se identifica engrosamiento septal y algunos pequeños nódulos perilinfáticos adyacentes a la masa principal. Leve derrame pleural derecho, de mayor magnitud. Las adenopatías subcarinales y periesofágicas, así como las hiliares y paratraqueales derechas conforman conglomerados, sin un plano de separación evidente con la masa principal. Corazón de tamaño normal. Ateromatosis aorto-coronaria. Esqueleto torácico sin lesiones infiltrativas evidentes. El resto del cuerpo vertebral T8, sin cambios.

Impresión diagnóstica:
Examen sin evidencias de tromboembolismo pulmonar. Masa pulmonar superior derecha de aspecto neoplásico, con extensión al hilio pulmonar y mediastino derechos y compromiso extenso de la arteria pulmonar y bronquios principales derechos según lo descrito. Nódulos pulmonares bilaterales, sin cambios Adenopatías mediastínicas e hiliares pulmonares, conformando conglomerados de leve mayor tamaño. Leve derrame pleural derecho, de mayor cuantía en estudio previo. Resto sin cambios significativos.